TC de tórax
Hallazgos: Árbol traqueo-bronquial principal permeable, con leve engrosamiento de las paredes bronquiales y escasas secreciones. Pulmones sin imágenes de condensación ni nódulos sospechosos. Superficies pleurales y pericárdica sin alteraciones. Se ha resuelto el derrame pleural bilateral. Corazón de tamaño normal. Grandes vasos mediastínicos de trayecto y calibre normales. Han reducido significativamente su tamaño las numerosas adenopatías y conglomerados adenopáticos mediastínicos e hiliares descritos en tomografía previa. A modo de ejemplo, las subcarinales e hiliares bilaterales miden actualmente hasta 8 mm en su eje menor (previamente de 18 mm y 15 mm respectivamente). También se observan de significativo menor tamaño las restantes adenopatías cervicales inferiores, supraclaviculares, axilares, mamarias internas y retrocrurales bilaterales. Esqueleto torácico sin lesiones destructivas ni infiltrativas evidentes. Pequeños nódulos tiroideos hipodensos de hasta 5 mm, sin cambios.
Impresión: Significativa reducción de tamaño de las numerosas adenopatías mediastínicas, hiliares y parietales bilaterales. Resolución del derrame pleural bilateral. Resto del estudio sin cambios significativos.